INFORME DE TC DE TÓRAX
HALLAZGOS: Enfisema pulmonar Derrame pleural con signos de loculación a derecha. Un loculo es posterior en tercio medio e inferior. .Otro loculo es paracardiaco anterior y se extiende desde el tercio superior al inferior. Pequeño derrame pleural a izquierda sin signos de loculación, Focos de condensación en el lóbulo medio y lóbulos inferiores. Areas de atenuación en vidrio esmerilado y reticulo en ambos lobulos superiores. Cateter y linea venosa a derecha con sus extremos distales en vena cava superior. No se observa neumotórax, Sonda transesofagica avanzada hasta abdomen. Canula de traqueostomía en posición adecuada. No se observa signos de dehiscencia de la esternotomía. Asas de alambre in situ.